Tomografía computada de tórax
Descripción de hallazgos: Árbol tráqueo-bronquial principal permeable. Algunas secreciones traqueales. Grandes vasos mediastínicos de trayecto y calibre normal. Pulmones sin focos de condensación ni nódulos sospechosos. Engrosamiento subpleural y tenues densidades reticulares hacia aspecto anterior de la língula inferior, subyacente a la mama izquierda, de aspecto post actínico. Densidades nodulares subpleurales de hasta 4mm con patrón de calcificación benigna en lóbulo superior izquierdo. Nódulo en vidrio esmerilado de 5 mm en el segmento apicoposterior del lóbulo superior izquierdo (imagen 69), que no ha variado significativamente. Corazón de tamaño normal. No se observa derrame pleural ni pericárdico. Grandes vasos mediastínicos de calibre y trayecto conservado. No se aprecia linfonodos mediastínicos ni axilares aumentados de tamaño. No se identifican lesiones óseas de aspecto agresivo evidentes. Imagen esclerótica en cuerpo vertebral de T3, que por su morfología y densidad mayor a 1100 UH, puede corresponder a un foco de enostosis. Engrosamiento del plano dermo-epidérmico y celular subcutáneo de la pared torácica antero lateral y mama a izquierda, como hallazgos que también pueden corresponder a cambios post actínicos. Reservorio de quimioterapia región pectoral derecha, con catéter insinuado en vena subclavia.
Impresión: Estudio sin evidencia de diseminación de torácica de primario conocido. Nódulo en vidrio esmerilado apical izquierdo estable. Cambios pulmonares subyacentes a la mama izquierda, de aspecto post actínico. Hallazgos en relación a la mama y pared torácica izquierdas, impresionan de origen post actínico.